Informe de TC de tórax
Hallazgos: Tráquea y bronquios principales permeables. Disminución de volumen del pulmón derecho. En el lóbulo medio se observa compromiso pulmonar subpleural sugerente de fibrosis en relación a fractura costal antigua consolidada. Atelectasia pasiva parcial del lóbulo inferior derecho secundaria a gran hernia hiatal, con ascenso de fondo y cuerpo gástrico, cabeza y cuerpo pancreáticos, los que además presentan algunas calcificaciones y estructuras vasculares esplenomesentéricas al tórax. Atelectasias subsegmentarias en língula, LII y lóbulo medio. Dos nódulos completamente calcificados pulmonares derechos, benignos. No se observa nódulos mayores de 4 mm. Pleura y pericardio impresionan normales. Corazón de tamaño normal. Grandes vasos mediastínicos de trayecto y calibre normal. Placas de ateroma calcificadas en arterias coronarias. Linfonodos mediastínicos e hiliares de tamaño y aspecto normal. Fracturas costales antiguas consolidadas en los arcos anteriores de la cuarta, quinta y sexta costillas derechas. Espondilosis y acuñamiento de cuerpos vertebrales dorsales medios e inferiores.
Impresión: Gran hernia hiatal según lo descrito, con atelectasia parcial del lóbulo inferior derecho. Ateromatosis coronaria. Fracturas costales derechas antiguas con leve fibrosis pulmonar adyacente en LM.